Tomografía computada de tórax

Hallazgos:
Tráquea y bronquios fuentes permeables. No se observa imagen de condensación, nódulos, derrame pleural ni neumotórax. No se observa linfonodos mediastínicos mayores de 10 mm. Linfonodo epipericárdico derecho, que mide 7 mm, sin variaciones. Corazón de tamaño normal. Sin derrame pericárdico. Tronco de la arteria pulmonar de calibre normal, mide 26 mm. Aorta de calibre y trayecto normal. Esqueleto torácico sin lesiones destructivas.

Impresión diagnóstica:
Estudio sin evidencia diseminación intratorácica.